Tomografía computada de tórax
Descripción de hallazgos: Aorta torácica de trayecto conservado en todos sus segmentos. Medidas de la aorta: Segmento Medida (mm) Anillo valvular aórtico 26 Porción sinusal 41 Unión sino-tubular 34 Aorta ascendente 38 Arco aórtico 29 Aorta descendente 27 Tronco de la arteria pulmonar de 34 mm de diámetro. Corazón de tamaño normal. Linfonodos mediastínicos de tamaño normal. Superficies pleurales y pericardio sin alteraciones. Árbol traqueo-bronquial principal permeable. Leve derrame pleural bilateral mayor a derecha. Engrosamiento de los septos reflejando congestión pulmonar. Cambios degenerativos multisegmentarios de la columna dorsal.
Impresión: Sin evidencia de síndrome aórtico agudo. Leve dilatación de la aorta ascendente. Dilatación del tronco de la arteria pulmonar. Derrame pleural bilateral. Signos de congestión pulmonar.